Tomografía computada de tórax

Hallazgos:
Examen técnicamente adecuado con buena opacificación de la arteria pulmonar y sus ramas. No se observa defectos de llenado sugerentes de trombos. Tronco de la arteria pulmonar mide 21 mm. Grandes vasos de trayecto y calibre normal. Mínima ateromatosis del arco y aorta descendente. Origen común de tronco braquiocefálico derecho y ACC izquierda como variante. Cámaras cardíacas de tamaño conservado, con relación VD/VI< a 1. No se observa derrame pericárdico. Adenopatías paratraqueales inferiores de hasta 11 mm. Superficies pleurales sin alteraciones. Vía aérea central permeable. Leve engrosamiento de las paredes bronquiales. Tapones mucosos endobronquiales. No se observa focos de condensación. Pequeños focos en vidrio esmerilado periférico en segmento superior y basal posterior del LID, otro apicoposterior del LSI y otro medial-anterior del LII. Determinan un compromiso menor del 5% del volumen pulmonar. No se observa nódulos sospechosos. Disminución de la densidad hepática. No se observa lesiones óseas de aspecto agresivo. Cambios degenerativos multisegmentarios de la columna, mayor cervical bajo. Secuela de fractura costocondral del séptimo arco a derecha.

Impresión:
Sin evidencia de tromboembolismo pulmonar. Pequeños focos neumónicos por COVID-19 en evolución. Adenopatías mediastínicas de aspecto reactivo. Leve ateromatosis aórtica. Esteatosis hepática difusa.